Informe de TC de tórax

Hallazgos:
Vía aérea principal permeable. Enfisema pulmonar paraseptal leve. No se observa focos de condensación. Bandas atelectásicas en lóbulo medio y língula. No se identifican nódulos sospechosos. Las pequeñas imágenes nodulares descritas previamente no presentan variaciones. Reservorio de quimioterapia pectoral derecho, con extremo de catéter en vena cava superior. Grandes vasos mediastínicos permeables y de calibre normal. Placas de ateroma parcialmente calcificadas parietales aórticas, algunas placas hipodensas de superficie irregular en la aorta descendente. Corazón sin variaciones. No se observa derrame pleural ni adenopatías. No se observan lesiones óseas.

Impresión:
Pequeñas imágenes nodulares sin cambios